Tomografía computada de tórax

Hallazgos:
Tráquea y bronquios principales permeables, sin lesiones. Algunas bronquiectasias y bronquiolectasias cilíndricas en lóbulos superiores y lóbulo medio. Pulmones presentan múltiples nódulos sólidos de disposición aleatoria, en todos los lóbulos, de distintos tamaños, el mayor de 22 mm en el segmento basal medial del lóbulo inferior derecho (imagen 223). No se observa condensaciones ni engrosamiento intersticial. Superficies pleurales conservadas, derrame pleural laminar bilateral. Linfoadenopatías cervicales inferiores izquierdas de hasta 24 mm y paraesofágica inferior izquierda de 12 mm. Marcada disminución de calibre de las venas yugular interna y braquiocefálica derechas, con desarrollo algunas colaterales en la pared torácica anterior. Restantes vasos mediastínicos de calibre y trayecto conservado. Corazón de tamaño normal. Sin derrame pericárdico. Esófago con sonda con extremo distal en cámara gástrica. Esqueleto torácico sin lesiones. Pequeños nódulos tiroideos. Catéter central izquierdo con extremo distal en vena cava superior. Leve enfisema de partes blandas en el sitio de acceso del catéter.

Impresión:
Múltiples nódulos pulmonares compatibles con localizaciones secundarias. Linfoadenopatías mediastínica izquierda y cervicales inferiores izquierdas. Bronquiectasias bilaterales. Signos de trombosis venosa crónica yugular interna y braquiocefálica derecha.